TC DE TÓRAX

HALLAZGOS:
Árbol traqueo-bronquial principal permeable. Pulmones sin imágenes categóricas de condensación. Ha aparecido moderado derrame pleural derecho y leve izquierdo, con atelectasias del lóbulo inferior derecho, parcial del lóbulo medio y subsegmentarias del lóbulo inferior izquierdo. Persiste la opacidad nodular en vidrio esmerilado de 5 mm en el segmento apicoposterior del lóbulo superior izquierdo (imagen 101), sin cambios. No han aparecido nuevo nódulos pulmonares. Leve derrame pericárdico. Corazón de tamaño normal. Grandes vasos mediastínicos de calibre y trayecto conservados. En este estudio no dirigido ya no es evidente la imagen sugerente de tromboembolismo pulmonar en la rama derecha de la arteria pulmonar descrita en tomografía de abdomen y pelvis del 19 de junio de 2018. Menor representación del árbol arterial pulmonar de ramas segmentarias en lóbulo inferior derecho. Escasas calcificaciones en territorio coronario izquierdo. No se observa linfonodos mediastínicos aumentados de tamaño. Esqueleto óseo torácico sin lesiones infiltrativas evidentes. Pequeños nódulos tiroideos, con uno calcificado a izquierda, sin cambios. Resto sin cambios.

IMPRESIÓN DIAGNÓSTICA:
Ha aparecido moderado derrame pleural derecho y leve izquierdo, con atelectasias del lóbulo inferior derecho, parcial del lóbulo medio y subsegmentarias basales izquierdas Leve derrame pericárdico. Nódulo pulmonar izquierdo en vidrio esmerilado, sin cambios. Menor representación del árbol arterial pulmonar de ramas segmentarias para el lóbulo inferior derecho, que pudiera ser por artefacto de flujo o secundario a tromboembolismo pulmonar derecho ya conocido. Ateromatosis coronaria. Nódulos tiroideos sin cambios.